Tomografía computada de tórax
Hallazgos: Árbol tráqueo-bronquial principal permeable. Grandes vasos mediastínicos de trayecto y calibre normal. Pulmones hipo insuflados. Foco de condensación - atelectasia bibasales y en el segmento posterior del lóbulo superior derecho. Atelectasia subsegmentaria en el segmento lingular. Leve cantidad de derrame pleural. No se observa linfonodos mediastínicos aumentados de tamaño. Corazón de tamaño normal.
Impresión: Foco de condensación - atelectasia bibasales y en el segmento posterior del lóbulo superior derecho Leve cantidad de derrame pleural.